Descripción de hallazgos: Árbol traqueo-bronquial principal permeables. Secreciones a nivel de la tráquea. Artefacto por movimiento respiratorio hacia las bases pulmonares. Ascenso del hemidiafragma izquierdo que sugiere una paresia diafragmática. Masa pulmonar ubicada en el lóbulo superior izquierdo de 90 x 83 mm, que invade el tejido adiposo del mediastino y bronquios para los segmentos apicoposterior y anterior del lóbulo superior izquierdo. Alcanza las vecindades de la carina, rodea el cayado aórtico, vasos supraaórticos, particularmente arteria subclavia y vertebral izquierda, y parte de la arteria pulmonar izquierda en su región superior. Contacta la pared de la tráquea en la región superior y la rechaza levemente a derecha. También compromete los vasos pulmonares a izquierdos de los segmentos descritos. Se asocia además a engrosamiento septal liso del parénquima pulmonar adyacente, posiblemente por bloqueo linfático. Moderado enfisema centrolobulillar y paraseptal de predominio en lóbulos superiores. Superficies pleurales normales, sin derrame. Corazón de tamaño normal. El pericardio no se define la región superior en relación a la masa descrita. Tronco de la arteria pulmonar mide 23 mm. Aorta de calibre normal y permeable. Adenopatía paratraqueal inferior izquierda de 13 mm en el eje menor. Linfonodos mediastínico prevascular de hasta 7 mm. Adenopatías hiliares izquierdas. Esqueleto torácico sin lesiones traumáticas ni destructivas.
Impresión: Masa pulmonar neoplásica en el lóbulo superior izquierdo con signos de invasión del mediastino. Adenopatías mediastínicas. Moderado enfisema pulmonar.